Hallazgos:
La aorta ascendente tiene un diámetro de 25 mm y no presenta calcificaciones, el arco aórtico y aorta descendente son de calibre normal y presenta calcificación leve. Los troncos supraaórticos presentan calcificación leve. Calcificación severa de los tres vasos coronarios. Corazón de tamaño normal, pericardio fino, sin derrame ni calcificaciones. Múltiples linfonodos mediastínicos, un ganglio paratraqueal alto mide 11 mm. Arteria pulmonar de calibre normal. Vía aérea central permeable, pulmones parcialmente insuflado, presentando banda parenquimatosa retractiles de aspecto residual en el lóbulo superior derecho asociado a algunos bronquios dilatados. No observo foco de consolidación. No hay contacto directo de la tabla interna del esternón con estructuras cardíacas o vasculares mayores de mediastino.

Impresión:
Calcificación severa de los tres vasos coronarios. Ausencia de calcificaciones en sitio de canulación aórtico. Bandas cicatriciales en el parénquima pulmonar del lóbulo superior derecho. Adenopatía mediastínica, inespecífica.